Informe de TC de tórax

Hallazgos:
Leve artefacto de movimiento. Adecuado contraste de arteria pulmonar y ramas principales. No se observa defectos de llene sugerentes de trombos. Corazón de tamaño normal, con una relación ventrículo derecho/ventrículo izquierdo menor a 1. Calcificaciones en arterias coronarias. Aorta torácica permeable y de calibre normal. Linfonodos mediastínicos e hiliares de tamaño normal. Vía aérea principal permeable. No se observa imágenes de condensación. No se observa derrame pleural ni neumotórax. Hernia hiatal por deslizamiento.

Impresión:
Examen sin evidencias de tromboembolismo pulmonar. Ateromatosis cálcica de arterias coronarias. Hernia hiatal por deslizamiento.